Tomografía computada de tórax
Hallazgos: Taquicardia persistente, sospecha de tromboembolismo pulmonar y de neumomediastino profundo. Se compara con examen del 5 de noviembre de 2019. Hallazgos. Adecuado contraste de la arteria pulmonar y sus ramas, no se identifica defectos de llenado sugerentes de trombos. Tronco de la arteria pulmonar de calibre conservado, mide 29 mm. Corazón de tamaño normal, no se observa derrame pericárdico. Calcificaciones en arterias coronarias. Aorta torácica permeable y de calibre normal. Dilatación de arterias bronquiales e intercostales. No se observaron adenopatías mediastínicas. El neumomediastino ha disminuido significativamente, actualmente leve anterior. No se observa colecciones líquidas mediastínicas, tampoco derrame pleural. Vía aérea principal permeable. Dilatación acentuada de la tráquea y bronquios principales. Gran divertículo traqueal posterolateral derecho. Bronquiectasias varicosas y quísticas que comprometen gran parte del pulmón derecho y parte del lóbulo superior izquierdo. Nódulos centrolobulillares en vidrio esmerilado en el lóbulo inferior izquierdo, asociado a pequeños focos de relleno alveolar parcheados periféricos, también hay algunas áreas de relleno alveolar en el lóbulo inferior derecho; estos últimos hallazgos parenquimatosos han disminuido levemente respecto a examen previo. Engrosamientos pleuroparenquimatosos extensos retráctiles en lóbulos superiores y regiones medias de ambos pulmones. No se observan lesiones óseas de carácter agresivo.
Impresión: Sin evidencia tromboembolismo pulmonar. Nódulos centrolobulillares del lóbulo inferior izquierdo y condensaciones basales bilaterales, posiblemente de origen infeccioso, de leve menor cuantía. Traqueobroncomegalia y bronquiectasias bilaterales. Engrosamientos pleuroparenquimatosos superiores bilaterales que plantean el diagnóstico de fibroelastosis pleuropulmonar. Neumomediastino, de menor cuantía. Ateromatosis coronaria.